Informe de TC de tórax

Hallazgos:
Se obtiene contraste adecuado de la arteria pulmonar y sus ramas. El tronco de la arteria pulmonar se observa de calibre dentro de rangos normales (2,3 cm). En la rama segmentaria basal posterior del lobulo inferior derecho se observa un defecto filiforme que pudiera corresponder a trombo parcialmente resuelto. Cámaras cardíacas de tamaño dentro de rangos normales. Relación VD/VI menor a 1. El árbol tráqueo bronquial principal se observa permeable. Imágenes de enfisema centrolobulillar y paraseptal en ambos pulmones. En ambos pulmones se observa areas de atenuación en vidrio esmerilado y algunas densidades centrolobulillares que pueden guardar relación con enfermedad pulmonar relacionada al tabaco tipo bronquiolitis respiratoria o bronquiolitis respiratoria asociada a enfermedad intersticial (BR/ILD). Pequeños nódulos calcificados en el lóbulo superior izquierdo. Pequeño nódulo de 3 mm en el segmento anterior del lobulo superior derecho. Aorta de calibre normal. No se observa linfonodos mediastínicos mayores de 10 mm en el eje menor. Escasa placas calcificadas en las paredes aórticas.

Impresión:
Imagen sospechosa de trombo filiforme en rama segmentaria del lobulo inferior derecho. Enfisema pulmonar. Hallazgos compatibles con enfermedad pulmonar relacionada al tabaco (BR/ILD). Nódulo pulmonar de naturaleza indeterminada en el lobulo superior derecho menor de 4 mm.